TOMOGRAFÍA COMPUTADA DE TÓRAX

HALLAZGOS:
Árbol traqueo-bronquial principal permeable. Pulmones adecuadamente insuflados, sin imágenes de condensación. Tres nódulos solidos de 3 mm en segmentos basales del LII (imagen 91, 97,107). Nodulo solido de 4 mm en el segmento lingular del LSi (imagen73). Pequeño nodulo calcificado de aspecto benigno en el lobulo inferior derecho. Atelectasia subsegmentaria basal posterior izquierda. Superficies pleurales y pericardio sin alteraciones. Corazón de tamaño normal. Ateromatosis coronaria, Grandes vasos mediastínicos de trayecto y calibre normales. Ateromatosis aórtica. No se observan linfonodos mediastínicos aumentados de tamaño. Esqueleto torácico sin lesiones traumáticas ni infiltrativas evidentes. Espondilosis dorsal.

IMPRESIÓN:
Nódulos pulmonares de naturaleza indeterminada. Atelectasia subsegmentaria basal posterior izquierda. Ateromatosis aórtica y coronaria.